TOMOGRAFÍA COMPUTADA DE TÓRAX
HALLAZGOS: Árbol traqueo-bronquial principal permeable. Secreciones en los bronquios principales. Engrosamiento bronquial bilateral. Atelectasia subsegmentaria basal posterior izquierda No se observan imágenes de condensación ni nódulos mayores a 4 mm Engrosamiento pleural focal nodular basal posterior izquierda, asociado a calcificaciones, de aspecto residual. Derrame pleural laminar derecho. Corazón de tamaño normal. Pericardio sin alteraciones Grandes vasos mediastínicos de trayecto conservados. Tronco de la arteria pulmonar mide 28 mm de diámetro. Aorta ascendente mide 32 mm al mismo nivel. Ateromatosis aortica. No se observan linfonodos mediastínicos aumentados de tamaño. Esqueleto torácico sin lesiones traumáticas ni infiltrativas evidentes. Espondilosis dorsal media
IMPRESIÓN: Derrame pleural laminar derecho. Placa pleural focal basal posterior, sin cambios significativos respecto a examen previo. Ateromatosis aortica.